Informe de TC de tórax
Descripción de hallazgos: En el parénquima pulmonar persiste la involución quística de la metástasis pulmonares sin cambios al comparar con estudio previo. No se observa aparición de nódulos pulmonares. Superficies pleurales normales, sin derrame. Grandes vasos de configuración y calibre conservado. Corazón de tamaño normal. No se observan linfonodos hiliares o mediastínicos aumentados de tamaño.
Impresión: Involución quística de las metástasis pulmonares sin cambios al comparar con examen previo.